TC de tórax
Hallazgos: Árbol traqueo-bronquial principal permeable. No se observa imagen de condensación ni nódulos sospechosos. Bronquiectasias en segmento basal medial del lóbulo inferior derecho. Atelectasias bibasales. Leve derrame pleural bilateral. Corazón de tamaño normal. Leve cantidad líquido pericárdico Grandes vasos mediastínicos de trayecto y calibre normales. No se observan linfonodos mediastínicos aumentados de tamaño. Fractura antigua en el 5° arco costal derecho. Foco de enostosis en el 5° arco costal izquierdo. Catéter venoso subclavio derecho con extremo distal en vena cava superior. Edema del tejido celular subcutáneo de la pared torácica.
Impresión: Examen sin signos de enfermedad pulmonar intersticial. Leve derrame pleural bilateral. Atelectasias bibasales. Bronquiectasias en lóbulo inferior derecho. Edema del tejido celular subcutáneo de la pared torácica.